Antecedentes clínicos:
Derrame pleural persistente, sospecha de neumonía, trastorno congestivo post PCR.

Hallazgos:
Vía aérea principal permeable. Extensos focos de relleno alveolar que comprometen gran parte del pulmón derecho y la región perihiliar del lóbulo superior izquierdo. Engrosamiento septal y del intersticio axial liso bilateral, de predominio a derecha. Pequeños nódulos pulmonares derechos calcificados, benignos. Leve derrame pleural izquierdo. Leve neumotórax derecho. En particular, sólo se observa derrame laminar a derecha. Un catéter de drenaje tipo pigtail se encuentra en el espesor del parénquima en la región basal del pulmón derecho. Aumento de calibre del tronco de la arteria pulmonar hasta 34 mm. Aorta torácica de calibre normal. Corazón aumentado de tamaño forma global. Calcificaciones en arterias coronarias y stent en arterias coronarias DA y derecha. Leve derrame pericárdico. Linfonodos mediastínicos prevasculares, paratraqueales superiores e inferiores derechos, subcarinales, paracardíacos derechos e hiliares bilaterales aumentados de tamaño hasta 13 mm. Fracturas de los arcos costales 2º y 6º arco anteriores derechos y del 2do al 8vo anteriores izquierdos, con signos de consolidación en evolución, ninguna desplazada.

Impresión:
Extensa neumonía derecha y pequeños focos de condensación en lóbulo superior izquierdo. Signos de edema pulmonar. Derrame pleural izquierdo leve y mínimo hidroneumotórax derecho. Cardiomegalia. Ateromatosis coronaria. Leve derrame pericárdico. Dilatación de la arteria pulmonar. Adenopatías hiliares y mediastínicas. Fracturas costales bilaterales.